TC de tórax

Descripción de hallazgos:
Tráquea y bronquios principales permeables. Persisten pequeños nódulos pulmonares de diámetro inferior a 4 mm en ambos lóbulos superiores sin variación. Finas atelectasias subsegmentarias en ambos campos pulmonares. Mínimo derrame pleural bilateral no evidente en estudio previo. Persisten adenopatías mediastínicas, aquella presente en la cadena mamaria interna izquierda ha aumentado levemente de tamaño (de 9 a 11 mm), así también ha aumentado de tamaño una adenopatía yugular inferior izquierda, de 8 a 11 mm. Esófago torácico de características normales. Aorta torácica tortuosa. Corazón de tamaño normal, mínimo derrame pericárdico. Persiste compromiso óseo a lesiones escleróticas, sin variación significativa.

Impresión diagnóstica:
Control de neoplasia diseminada con presenta de adenopatías mediastínicas, de las cuales dos (no target) han aumentado levemente de tamaño. Compromiso óseo sin variación. Aparición del leve derrame pleural bilateral. INFORME PACIENTE PROTOCOLO SEGÚN RECIST LESIONES TARGET Nº Órgano Subsitio Medidas (mm) 1 Mediastino paratraqueal derecho 10 Sumatoria Total 10 LESIONES NO TARGET Nº Órgano Subsitio 1 mediastino Paratraqueal superior derecho, mamaria interna izquierda Presentes, aumento de tamaño 2 Pulmon, nodulo 2 mm LSD Presente 3 Pulmon nodulo 2 mm LSI Presente 4 Osea, lesion esclerotica Columna dorsal Presente 5 Osea, lesion esclerotica Esternon y costillas Presente 6 cuello supraclaviculares Presente 7 cuello Cervicales inferiores Presente , aumento de tamaño LESIONES NUEVAS : no hay /addendum 14-Jan-13 Addendum creado por [NOMBRE] Addendum: El derrame pleural descrito es inespecífico y no de aspecto neoplásico.